Informe de TC de tórax

Descripción de hallazgos:
Via aerea central permeable. Condensación del lóbulo inferior izquierdo comprometiendo parcialmente los segmentos basales. Bandas atelectasicas bibasales y lingulares. Leve derrame pleural izquierdo. Grandes vasos mediastínicos de trayecto y calibre normal. Placas de ateroma aortica y de vasos supraaorticos. Corazón de tamaño normal. Leve derrame pericardico. Linfonodos calcificados subcarinales.

Impresión diagnóstica:
Condensación basal izquierda y bandas atelectasicas bilaterales. Leve derrame pleural izquierdo. Leve derrame pericardico.